DESCRIPCIÓN DE HALLAZGOS:
Catéter epicutáneo derecho con extremo insinuado en aurícula derecha. Examen técnicamente adecuado, con buena opacificación de la arteria pulmonar y sus ramas. No se observan defectos de llene en el árbol arterial pulmonar compatibles con trombos. Tronco de la arteria pulmonar de diámetro conservado, mide 19 mm. Cámaras cardiacas de tamaño conservado, con relación VD/VI < 1. Grandes vasos mediastínicos sin alteraciones. Linfonodos calcificado hiliares derechos, paratraqueal inferior derecho y subcarinal, de tamaño conservado. No se observa derrame pleural. Pericardio sin alteraciones. Tubo endotraqueal. Secreciones en el bronquio fuente derecho. Pulmones adecuadamente insuflados, sin imágenes de condensación. Nódulo sólido de 5 mm en segmento apical izquierdo, inespecífico (imagen 48) Nódulo sólido cavitado de 8 mm en el segmento apical derecho, indeterminado (imagen 77) Esqueleto torácico sin lesiones evidentes.

IMPRESIÓN DIAGNÓSTICA:
Estudio sin evidencias de tromboembolismo pulmonar. Nódulo pulmonar derecho cavitado, de naturaleza indeterminada. Linfonodos calcificados. Secreciones endobronquiales derechas.